Descripción de hallazgos:
Tráquea y bronquios principales permeables. Engrosamiento bronquial de lóbulos inferiores. No se observan focos de condensación. Patrón de atenuación no homogénea del parénquima pulmonar, inespecífico. Imágenes de impactación mucosa, p.ej. en segmentos basales posteriores de lóbulos inferiores y en lóbulo superior derecho, donde se observa una imagen nodular en segmento apical de 6 mm (Imagen 83) que puede corresponder a un foco de impactación . Engrosamiento pleuroparenquimatoso biapical, inespecífico. Atelectasias parciales de segmentos basales posteriores. Densidades lineales subpleurales bilaterales, de probable origen hipoventilatorio. Nódulo sólido subpleural de 5 mm en segmento medial del lóbulo inferior derecho (Imagen 175). Restantes densidades nodulares menores de 5 mm. Superficies pleurales sin alteraciones. Corazón levemente aumentado de tamaño. Stent en DA y calcificaciones coronarias. No se identifica derrame pericárdico. Grandes vasos mediastínicos permeables, de calibre normal. Extensa ateromatosis aórtica mixta con placas en arco aórtico, aorta descendente y en vasos supraaórticos. No identifico adenopatías mediastínicas. Linfonodo calcificado paratraqueal derecho. Esqueleto torácico sin lesiones agresivas. Cambios degenerativos de la columna lumbar. Hernia hiatal por deslizamiento. Catéter yugular derecho con su extremo distal insinuándose en aurícula derecha.

Impresión:
Cambios Inflamatorios de la vía aérea distal. Imagen nodular apical derecha, que si bien puede corresponder a impactación mucosa, se sugiere controlar. Leve cardiomegalia. Enfermedad ateromatosa coronaria. Extensa ateromatosis aórtica y de vasos supraaórticos. Hernia hiatal.